TC DE TÓRAX

DESCRIPCIÓN DE HALLAZGOS:
Árbol traqueo-bronquial principal permeable. No se observan imágenes de condensación ni nódulos mayores de 6 mm. Trazas de enfisema centrolobulillar. Superficies pleurales y pericardio sin alteraciones. Corazón de tamaño normal. Grandes vasos mediastínicos de trayecto y calibre normales. Como variante anatómica se identifica el origen de la AC común izquierda desde del tronco braquiocefálico. No se observan linfonodos mediastínicos aumentados de tamaño. Esqueleto torácico sin lesiones. Espondilosis dorsal.

IMPRESIÓN:
Examen sin hallazgos significativos.